Hallazgos:
Vía aérea principal permeable. No se observan focos de condensación. Nódulo pulmonar de 11 mm densamente calcificado en el segmento superior del LII, con otros dos nódulos satélites de 5 y 3 mm de diámetro, también densamente calcificados. Nodulo de 5 mm adosado a la superficie pleural en el lóbulo inferior izquierdo, con aspecto de linfonodo intrapulmonar (imagen 88). No se observa derrame pleural. No se observa linfonodos mediastínicos aumentados de tamaño. Corazón y vasos mediastínicos de tamaño normal.

Impresión:
Nodulos pulmonares de aspecto benigno, tres de ellos calcificados y otro con aspecto de linfonodo intrapulmonar.